TOMOGRAFÍA COMPUTADA DE TÓRAX
HALLAZGOS: Examen técnicamente adecuado, con buena opacificación de la arteria pulmonar y sus ramas. No se observan defectos de llene en el árbol arterial pulmonar compatibles con trombos. Tronco de la arteria pulmonar de 24 mm de diámetro. Cámaras cardíacas de tamaño conservado, con relación VD/VI < 1. No se identifica derrame pericárdico. Grandes vasos mediastínicos de calibre normal. Ateromatosis del arco aórtico. No se observan adenopatías mediastínicas. Árbol traqueo-bronquial principal permeable. Leve engrosamiento pleural apical bilateral, discretamente mayor a izquierda. No se observa derrame pleural ni neumotórax. Pulmones adecuadamente insuflados, sin imágenes de condensación ni nódulos. Finas atelectasias lineales en el segmento basal posterior derecho. Espondilosis dorsal, no se observan lesiones óseas de aspecto agresivo. Lesión de aspecto quístico renal izquierda, parcialmente visualizada.
IMPRESIÓN: Examen sin evidencias de tromboembolismo pulmonar. Ateromatosis aórtica. Lesión quística renal izquierda.